Informe de TC de tórax
Hallazgos: Árbol tráqueo-bronquial principal permeable. Grandes vasos mediastínicos de calibre normal. Arteria subclavia derecha aberrante, con trayecto retroesofagico. Se observa derrame pleural derecho moderado con condensación atelectásica del lóbulo inferior derecho, en segmentos posterior y lateral. No se observa engrosamiento ni realce de las hojas pleurales con el medio de contraste. No se observa signos sugerentes de loculacion. Nódulo 4 mm en lóbulo superior derecho segmento apical y nódulo de 4mm en el segmento apico-posterior izquierdo. No se observa linfonodos mediastínicos aumentados de tamaño. Corazón de tamaño normal.
Impresión: Pequenos nódulos pulmonares de naturaleza indeterminada. Derrame pleural derecho moderado, sin signos sugerentes de empiema.